TC de tórax
Hallazgos: Árbol traqueo-bronquial principal permeable. Pulmones adecuadamente insuflados, sin imágenes de condensación. Nódulo menor a 4 mm en segmento anterior de LSI, sin cambios con examen previo. Superficies pleurales sin alteraciones. Corazón de tamaño normal. Pericardio sin alteraciones. Calcificaciones parietales coronarias y aorticas. Grandes vasos mediastínicos de trayecto y calibre normales. No se observan linfonodos mediastínicos mayores a 10 mm. Esqueleto torácico sin lesiones.
Impresión: Nódulo pulmonar sin cambios con estudio anterior. Ateromatosis calcica aortica y coronarias.